TC de tórax
Hallazgos: Traquea y bronquios principales permeables, de calibre conservado. Foco de condensación en el lóbulo inferior izquierdo central y periférico, asociado a áreas de vidrio esmerilado y leve derrame pleural ipsilateral. Leve enfisema paraseptal predominantemente lóbulo inferior derecho. Bronquiectasias quisticas en el segmento posterior del lóbulo superior derecho, algunas de ellas con contenido mucoso. Se observa también irregularidad de las paredes de los bronquios segmentarios del lóbulo superior derecho, lóbulo medio y segmento superior del lóbulo inferior derecho. Disminución difusa de la vascularización del LID compatible con obstrucción de la vía aérea. Grandes vasos mediastínicos de calibre conservado. La arteria pulmonar mide 24 mm, la aorta ascendente 29 mm y la aorta descendente 26 mm. No se observa linfonodos mediastínicos, hiliares ni parietales aumentados de tamaño. Corazón de tamaño normal. Pericardio sin alteraciones. Estructura ósea conservada.
Impresión: Foco de condensación en lóbulo inferior izquierdo, asociado a leve derrame pleural ipsilateral. Bronquiectasias quísticas en el lóbulo superior derecho. Signos de bronquiolitis obliterativa en el LID. Leve enfisema pulmonar.